Tomografía computada de tórax

Descripción de hallazgos:
Cambios postquirúrgicos de la pared torácica anterior derecha, con resección de los arcos anteriores y músculos intercostales desde la 5ª a la 10ª costilla. No se observan nódulos de partes blandas adyacentes al sitio quirúrgico. Tráquea y bronquios principales permeables, de calibre conservado. Persiste el aumento de atenuación en vidrio esmerilado en el aspecto lateral del LM y del LID, asociado a atelectasias subsegmentarias y áreas de fibrosis, en relación a los cambios postquirúrgicos. No se observan focos de condensación ni nódulos sospechosos. Pericardio sin alteraciones. No se observa derrame pleural. Corazón de tamaño normal. Grandes vasos mediastínicos de calibre y trayectos normales. Como variante anatómica la arteria vertebral izquierda se origina desde el arco aórtico. No se observan linfonodos mediastínicos mayores a 10 mm. Esqueleto torácico sin lesiones destructivas evidentes.

Impresión:
Estudio sin evidencia de recidiva torácica. Cambios post quirúrgicos de pared torácica y del parénquima pulmonar, sin cambios.